Informe de TC de tórax
Descripción de hallazgos: Árbol traqueo-bronquial principal permeable. Leve dilatación bronquial de la língula. Enfisema paraseptal y centroacinar moderado, sin cambios. Persisten algunos focos parcheados en vidrio esmerilado periféricos en los lóbulos inferiores, de similar distribución respecto a estudio previo. Los nódulos del LID permacen estables en número y tamaño, el mayor mide 7 mm (imagen 228). Los nódulos descritos paracisural izquierdo de 4 mm (imagen 142), apicoposterior del LSI de 4 mm (imagen 76) y en el segmento apical del LSD de 3 mm (imagen 86) sin cambios. Pequeños nódulos pulmonares menores de 4 mm en LSD, también sin cambios. Ya no es visible la opacidad nodular en vidrio esmerilado de la língula. No se observa derrame pleural. Corazón de tamaño normal. No se observa derrame pericárdico. Grandes vasos de trayecto y calibre normales. Ateromatosis cálcica aórtica, tronco arterial braquiocefálico y arterias coronarias. No se observa linfonodos mediastínicos aumentados de tamaño. Esqueleto torácico sin lesiones traumáticas ni destructivas. Leve disminución difusa de la densidad hepática, compatible con esteatosis. Quiste en el segmento IV hepático de 40 mm, sin cambios significativos.
Impresión diagnóstica: Enfisema pulmonar moderado asociado a algunos signos de enfermedad pulmonar intersticial relacionada a tabaco, estables. Nódulos pulmonares bilaterales de naturaleza indeterminada, sin cambios. Ateromatosis cálcica aórtica y de arterias coronarias.